Informe de TC de tórax
Hallazgos: El derrame pleural derecho es de menor cuantía que en examen previo con algunas burbujas en su interior sin clara distribución en su porción no declive. Leve neumotórax derecho libre, marginal. Atelectasias subsegmentarias en lóbulo inferior derecho, lóbulo medio y del segmento posterior del lóbulo superior derecho asociado al derrame. No se observa aparición de focos de condensación. Enfisema de partes blandas adyacentes en hemitórax derecho. Corazón y grandes vasos sin cambios. No se observan linfonodos mediastínicos de tamaño aumentado. Persiste sin cambios los hemangiomas de los cuerpos vertebrales de T6 y T12 y la imagen nodular hipodensa del cuerpo vertebral de T1 de aspecto no agresivo.
Impresión diagnóstica: Control de empiema drenado a derecha, de menor cuantía que en examen previo. Neumotórax marginal residual a derecha. Enfisema de partes blandas del hemitorax derecho, leve. Atelectasias subsegmentarias pulmonares derechas de menor cuantía que en examen previo.